TC DE TÓRAX
HALLAZGOS: El examen demuestra raíz aórtica de morfología tricúspide con velos finos. Los diámetros de la raíz aórtica obtenidos fueron de: Anillo: 28 mm. Senos : 51 mm. Unión seno tubular: 37 mm. Aorta ascendente : 36 mm. Arco aórtico de calibre normal, con origen conjunto del tronco arteria braquio cefálico y carótida común izquierda. Aorta descendente de calibre normal, sin evidencias de hematoma mural, disección, mínima ateromatosis a placas mixtas, algunas con superficie levemente irregular. Corazón de tamaño normal. Calcificaciones coronarias.
IMPRESIÓN: Dilatación de la raíz aórtica de predominio en el segmento sinusal.